Tomografía computada de tórax

Hallazgos:
Examen técnicamente adecuado, con buena opacificación de la arteria pulmonar y sus ramas. No hay defectos de llene en el árbol arterial pulmonar compatibles con tromboembolismo. Tronco de la arteria pulmonar de 27 mm de diámetro. Cámaras cardíacas de tamaño conservado, con relación VD/VI menor a 1. Aorta de calibre normal, sin evidencias de hematomas murales ni flaps de disección. Importantes artefactos de pulsación aórtica en raíz. Tronco vasculares supraaórticos permeables. Tráquea y bronquios de calibre normal, permeables. No hay evidencias de derrame pleural. No se observan imágenes de condensación ni nódulos pulmonares de carácter sospechoso. Tenues nódulos centrolobulillares en vidrio esmerilado en ambos lóbulos superiores. Opacidades pulmonares por decúbito. Esqueleto torácico sin lesiones de carácter destructivo. Se observa un ascenso de parte del fondo gástrico hacia el tórax, compatible con una hernia hiatal. Engrosamiento del esófago distal de 6mm y edema de la grasa periesofágica. Pequeño linfonodo reactivos periesofágico no mayores de 5 mm. No se identifican adenopatías mediastínicas. Ascenso del hemidiafragma derecho. Hipodensidad difusa del parénquima hepático, compatible con esteatosis hepática.

Impresión:
Examen sin evidencias de tromboembolismo pulmonar. Hernia hiatal. Leve engrosamiento del esófago distal asociado a edema de la grasa periesofágica adyacente. Leves signos de bronquiolitis respiratoria. Importante esteatosis hepática difusa.